Informe de TC de tórax
Hallazgos: Árbol traqueo bronquial principal permeable. No se observan focos de condensación. Enfisema paraseptal y centrolobulillar de predominio en lóbulos superiores. Opacidades reticulares aisladas en el segmento posterior del lóbulo superior y lóbulo inferior derecho, asociado a leve engrosamiento septal y bronquiectasias por tracción. En el pulmón derecho, se observa al menos 15 nódulos sólidos, distribuidos en los distintos lóbulos, el de mayor tamaño, mide 25 mm y está ubicado en el segmento basal medial (imagen 236).. En el pulmón izquierdo se observa al menos 7 nódulos, sólidos distribuidos en los distintos lóbulos, el de mayor, ubicado en el segmento superior del lóbulo inferior izquierdo y mide 35 mm. (imagen 134, serie 1). Superficies pleurales y pericardio sin alteraciones. Corazón de tamaño normal. Grandes vasos mediastínicos de trayecto y calibre conservados. No se observa adenopatías mediastínicas mayores de 10 mm. Engrosamiento parietal gástrico asimétrico e irregular a la curvatura menor, que alcanza las vecindades de la unión gastroesofágica. Numerosas lesiones focales de sustitución hepáticas con refuerzo periférico. Adenopatías del ligamento gastrohepático. Imagen de densidad líquida en el riñón izquierdo que corresponde a dilatación pielocalicial o un quiste parapiélico. Esqueleto torácico sin lesiones traumáticas ni infiltrativas evidentes.
Impresión: Metástasis pulmonares y hepáticas. Engrosamiento parietal gástrico de aspecto neoplásico. Enfisema pulmonar.